TOMOGRAFÍA COMPUTADA DE TÓRAX
HALLAZGOS: En el territorio vascular pulmonar se observa un defecto de llene en arteria para el lóbulo medio, en su segmento medial, compatible con un trombo. Persisten algunos defectos de llene en arterias segmentarias basales derechas. Aorta torácica sin variaciones. Ha disminuido las imágenes de infiltración hemática al comparar con estudio previo y la colección mediastínica anterior derecha. Corazón sin cambios. Leve derrame pericárdico. Condensación basal posterior derecha de similar cuantía que en estudio anterior. Derrame pleural laminar. Neumotórax laminar derecho. Persiste moderado derrame pleural izquierdo con atelectasia y condensación en el lóbulo inferior, sin cambios significativos. No se observan signos de tabicación. Tubo traqueal bien situado.
IMPRESIÓN: Trombo en arteria segmentaria para el lóbulo medio que no estaba presente en estudio anterior. Trombos residuales basales derecho. Disminución de colección mediastínica y el sangramiento a este nivel. Leve derrame pericárdico. Derrame pleural y neumotórax laminar derecho. Condensación basal posterior derecha sin cambios. Moderado derrame pleural izquierdo y atelectasia en el lóbulo inferior sin variaciones.